Informe de TC de tórax

Hallazgos:
En el segmento posterior del lóbulo superior derecho, se identifica al menos tres imágenes nodulares, irregulares, no mayores de 5 mm de diámetro. En el segmento superior del lóbulo inferior derecho se identifica dos nódulos adosados a la cisura, el mayor de 5 mm de diámetro. En el lóbulo inferior izquierdo, segmento basal anterior, se observa un nódulo de 4 mm de diámetro periférico. En el segmento apico-posterior del lóbulo superior izquierdo se identifica un nódulo central de 2 mm de diámetro. El árbol traqueobronquial principal se observa permeable. Las estructuras vasculares mediastínicas no presentan alteraciones. No se observa linfonodos mediatínicos aumentados de tamaño. Cámaras cardíacas de tamaño normal. No se observa derrame pericárdico.

Impresión diagnóstica:
Pequeños nódulos pulmonares de naturaleza indeterminada. Aquellos nódulos adosados a la cisura posiblemente corresponden a linfonodos intrapulmonares.